TC de tórax

Hallazgos:
Árbol tráqueo bronquial principal permeable. Leve engrosamiento bronquial bilateral.. No se identifican áreas de enfisema pulmonar. No se identifican focos de condensación ni nódulos pulmonares sospechosos. Superficies pleurales normales. Grandes vasos mediastínicos de calibre y trayecto normal. Atelectasia subsegmentarias de língula inferior y lóbulos inferiores. No se identifican adenopatías mediastínicas. Silueta cardíaca de tamaño normal. Pequeñas placas de ateromatosis calcificada en el arco aórtico y tronco arterial braquio cefálico. No se identifica lesiones óseas toráxicas destructivas.

Impresión:
Leves signos inflamatorios bronquiales. Atelectasias subsegmentarias basales. Ateromatosis calcificada aórtica y tronco arterial braquiocefálico.